Hallazgos: Tubo de traqueostomía bien situado. Enfisema pulmonar. Signos de edema pulmonar caracterizados por engrosamiento del intersticio axial y periférico, de contorno liso, mayor en las regiones inferiores y posteriores. Derrame pleural bilateral leve. Condensación y atelectasia en los lóbulos inferiores, mayor a derecha. Calcificaciones periféricas en los lóbulos inferiores. Grandes vasos de trayecto normal. Aumento de calibre del tronco de la arteria pulmonar, mide 34 mm. Corazón aumentado de tamaño. Leve cantidad de líquido pericárdico. Linfonodos mediastínicos levemente aumentados de tamaño. Vía venosa con extremo en vena cava superior. No se observan lesiones óseas destructivas.
Impresión: Signos de edema pulmonar. Derrame pleural bilateral. Condensación en los lóbulos inferiores. No se puede descartar un compromiso infeccioso asociado. Cardiomegalia. Aumento de calibre de la arteria pulmonar.